TC de tórax
Descripción de hallazgos: Arbol tráqueo bronquial principal permeable. En los segmentos superior y lateral del lóbulo inferior derecho y en el segmento antero-medial y posterior del lóbulo inferior izquierdo se identifican pequeños nódulos rodeados de un halo de vidrio esmerilado, todos menores a 4 mm, los cuales han disminuido de tamaño respecto al examen previo. No se identifican nódulos, masas o focos de condensación nuevos en este estudio. Superficies pleurales y pericardio sin alteraciones evidentes en este estudio sin contraste. Grandes vasos mediastínicos de calibre y trayectos conservados. El tronco de la arteria pulmonar mide aproximadamente 24 cm. y la raíz de la aorta mide 30 mm. No se observa linfonodos mediastínicos aumentados de tamaño. Esqueleto torácico sin lesiones. Catéter venoso yugular derecho con su extremo distal ubicado en aurícula derecha.
Impresión diagnóstica: Nódulos pulmonares de menor tamaño que en examen previo Resto del examen sin variaciones significativas.